Hallazgos:
Examen técnicamente adecuado, con buena opacificación de la arteria pulmonar y sus ramas. No se observan defectos de llene en el árbol arterial pulmonar compatibles con trombos. Tronco de la arteria pulmonar de 28 mm de diámetro. Cámaras cardiacas de tamaño conservado, con relación VD/VI < 1. Placas calcificadas en arterias coronarias. Grandes vasos mediastínicos de trayecto y calibre normales. Adenopatías mediastínicas e hiliares bilaterales, homogéneas, de contornos bien delimitados, sin signos de necrosis, de hasta 15 mm (subcarinal). Superficies pleurales y pericardio sin alteraciones. Árbol traquebronquial principal permeable. Engrosamiento bronquial difuso. Leve dilatación bronquial cilíndrica a los segmentos basales de los lóbulos inferiores. Numerosos nódulos centrolobulillares en vidrio esmerilado de predominio periférico y basal, que predominan en la regiones inferiores, particularmente en el lóbulo medio, língula y adyacente los senos costofrénicos, en gran número de ellos con morfología de árbol en brote. Pequeñas atelectasias de condensación en la língula y lóbulos inferiores. Adenopatía axilar izquierda a aislada de 12 mm en el eje menor. Estructura ósea sin lesiones. Pequeño adenoma suprarrenal izquierdo. Antecedentes clínicos: Sin evidencias de tromboembolismo pulmonar. Hallazgos compatibles con extensa bronquiolitis infecciosa. En el diagnóstico etiológico se sugiere considerar micobacteria atípica. Adenopatías mediastínicas e hiliares, posiblemente reactivas, sin embargo plantea el diagnóstico diferencial con otras entidades (sarcoidosis, enfermedad linfoproliferativa) Se sugiere controlar.